Informe de TC de tórax
Hallazgos: Arbol traqueo bronquial principal permeable. Opacidades en vidrio esmerilado nodulares y confluentes, difusas, bilaterales, con leve predominio a izquierda, compatibles con infeccion oportunista. Nódulo de 6 mm en segmento lateral de LM. No se observa derrame pleural. Tronco de arteria pulmonar mide 33 mm. Resto de los grandes vasos mediastínicos de calibre normal. Corazon de tamaño normal. Pericardio sin alteraciones. Linfonodo hiliar derecho de 14 mm.
Impresión diagnóstica: Signos compatibles con neumonía por germen oportunista. Nódulo pulmonar derecho de naturaleza indeterminada. Dilatación de tronco de arteria pulmonar. Linfonodo hiliar derecho aumentado de tamaño.